Descripción de hallazgos: Tráquea y bronquios principales permeables. Leve dilatación bronquiolar en língula y lóbulo medio. Nódulos centrolobulillares, algunos con distribución en " árbol en brote", engrosamiento bronquial y tapones mucosos de vía aérea periférica en lóbulo medio, língula y, en menor medida, en los segmentos posteriores de los lóbulos superiores y superior del lóbulo inferior derecho. Pequeños focos en vidrio esmerilado peribroncovasculares en segmentos basales antero-medial y lateral del lóbulo inferior izquierdo y en el lóbulo superior izquierdo. Pequeños focos de relleno alveolar en la língula y segmento medial del lóbulo medio. Nódulo solido de 5 mm en el segmento posterior lóbulo superior derecho y segmento apicoposterior del lóbulo superior izquierdo (imágenes 68 y 93). Opacidad nodular subpleural de 6 mm en el segmento basal posterior del lóbulo inferior derecho (imagen 243). Corazón de tamaño normal. Grandes vasos mediastínicos de calibre y trayecto normal. No se observa linfonodos mediastínicos mayor a 10 mm. Linfonodos mediastínicos e hiliares de tamaño normal. Linfonodos hiliares derechos calcificados. Esqueleto sin lesiones traumáticas ni infiltrativas. Fina calcificación de la glándula suprarrenal derecha.
Impresión: Hallazgos compatibles con bronquiolitis infecciosa bilateral. Vidrio esmerilado pulmonar izquierdo y pequeños focos de relleno alveolar en língula y lóbulo medio, de aspecto inflamatorio - infeccioso.